TC de tórax

Hallazgos:
Tráquea y bronquios principales permeables. Pulmones adecuadamente insuflados. Pequeños focos en vidrio esmerilado, uno en la periferia del segmento basal anteromedial del LII y otro redondeado en segmento anterior del LSD (imagen 150). Superficies pleurales y pericardio sin alteraciones. No se observa adenopatías mediastínicas. Corazón de tamaño normal. Grandes vasos mediastínicos de trayecto y calibre normal. Esqueleto torácico sin lesiones infiltrativas ni traumáticas evidentes.

Impresión:
Hallazgos pulmonares sugerentes de neumonía por COVID-19.